Hallazgos: Tráquea y bronquios principales permeables. En el parénquima pulmonar no se observan focos de condensación ni nódulos. No se identifica derrame pleural ni pericárdico. Corazón de tamaño normal. Grandes vasos mediastínicos de calibre conservado. No se identifican linfonodos mediastínicos aumentado de tamaño. No se identifican lesiones óseas traumáticas ni destructivas. Como hallazgo incidental se observa esteatosis hepática.
Impresión diagnóstica: Examen sin hallazgos patológicos.